Informe de TC de tórax
Hallazgos: Examen técnicamente limitado por artefacto de movimiento. Árbol traqueobronquial principal permeable. Pulmones hipo insuflados, retículo periférico de predominio basal posterior bilateral y algunas bronquiectasias por tracción. No se observa panalización No se identifica imágenes de condensación ni nódulos sospechosos. Bandas atelectásicas en lóbulo medio y basal posterior derecha. Superficie pericárdica sin alteraciones. Mínimo derrame pleural izquierdo. Corazón de tamaño aumentado a expensas de la aurícula izquierda. Prótesis valvular aórtica. Marcapasos con extremos de electrodos en aurícula y ventrículo derechos. Gruesas calcificaciones en el anillo la válvula mitral. Grandes vasos mediastínicos de trayecto normal. La arteria pulmonar mide 30 mm, sin alteración en la relación arteria pulmonar/aorta ascendente. Ateromatosis aórtica parcialmente calcificada. Linfonodos mediastínicos de tamaño normal. Alambres de esternotomía indemnes. Esqueleto torácico sin lesiones destructivas. Cambios degenerativos en columna dorsal.
Impresión diagnóstica: Examen sin evidencias de neoplasia intratorácica. Signos de enfermedad pulmonar intersticial difusa, con algunos elementos de fibrosis. Mínimo derrame pleural izquierdo. Cardiomegalia. Prótesis valvular aórtica. Ateromatosis aórtica.